TC de tórax

Hallazgos:
Examen técnicamente adecuado, con buena opacificación de la arteria pulmonar y sus ramas. No se observan defectos de llene en el árbol arterial pulmonar compatibles con trombos. Tronco de la arteria pulmonar con calibre aumentado, de 31 mm de diámetro. Cámaras cardiacas de tamaño conservado, con relación VD/VI < 1. Ateromatosis cálcica de la aorta y de los vasos supraaórticos. Aorta alongada. Resto de grandes vasos mediastínicos sin alteraciones. Linfonodos paratraqueales y subcarinales aumentados de tamaño. Superficies pleurales y pericardio sin alteraciones. Árbol traqueo-bronquial principal permeable. Tráquea de trayecto tortuoso. En el pulmón derecho se observa algunas bronquiectasias por tracción en el segmento posterior del lóbulo superior y en el lóbulo inferior. También se visualiza un pequeño foco de bronquiectasias por tracción en la língula. Pulmones sin imágenes de condensación ni nódulos. Aumento del diámetro anteroposterior de la caja torácica. Cambios degenerativos de la columna dorsal. Esqueleto torácico sin lesiones focales. Imagen de aspecto quístico renal derecha.

Impresión:
Examen sin evidencias de tromboembolismo pulmonar. Algunos signos de hipertensión pulmonar. Bronquiectasias por tracción bilaterales, más acentuada a derecha, que pueden corresponder a cambios de aspecto secuelar. Adenopatías mediastínicas.